TC de tórax
Hallazgos: Árbol tráqueo-bronquial principal permeable. No se observan imágenes de condensación ni nódulos. Superficies pleurales y pericardio sin alteraciones. No se observa derrame pleural ni neumotórax. Corazón de tamaño normal. Grandes vasos mediastínicos de trayecto y calibre normales. No se observa linfonodos mediastínicos ni hiliares aumentados de tamaño. Esqueleto torácico sin lesiones de aspecto agresivo.
Impresión: Examen sin hallazgos patológicos.